Hallazgos: Examen limitado por artefactos por movimiento. Árbol tráqueo-bronquial principal permeable. Grandes vasos mediastínicos de trayecto y calibre normal. El parénquima pulmonar presenta opacidades en vidrio esmerilado difusas bilaterales con un patrón en mosaico asociado a un infiltrado reticular intralobulillar y bronquioloectasias, con ausencia de panal y respeto de los senos costofrenicos posteriores, sin predominio en el eje craneo-caudal y axial (central o periférico). Dos pequeños quistes pulmonares. Leve derrame pleural bilateral mayor a izquierda. No se observa linfonodos mediastínicos aumentados de tamaño. Corazón de tamaño normal. Cateter venoso central en vena cava superior.
Impresión diagnóstica: Enfermedad pulmonar difusa con elementos de fibrosis con un patrón no típico de UIP. La asociación con patrón en mosaico y la presencia de algunos quistes hacen plantear como diagnostico Alveolitos extrínseca. Leve derrame pleural a izquierda.